Descripción de hallazgos:
Árbol tráqueo-bronquial principal permeable. Pulmones bien insuflados, sin sombras de condensación. Ha aparecido una imagen nodular de base pleural de 12 mm de diámetro a nivel del segmento superior del lobulo inferior izquierdo. Discreto engrosamiento pleural en el sector basal y posterior del hemitorax izquierdo. Nódulo de 5 mm en el segmento apicoposterior del lóbulo superior izquierdo (previamente media 6 mm). Nódulo subpleural de 6 mm en la língula, sin cambios respecto a examen previo. Nódulo de 9 mm en el segmento basal posterior del lóbulo inferior izquierdo (previamente 10 mm). Nódulo poligonal de 5 mm en el segmento lingular inferior , sin cambios. Opacidades reticulares corticales en lóbulo superior derecho, sin cambios respecto a examen previo. No se observa linfonodos mediastínicos aumentados de tamaño. Aorta de calibre normal. No se observa derrame pleural. Corazón de tamaño normal. Cateter de quimioterapia con su extremo distal insinuándose en vena cava superior.

Impresión:
Nódulos pulmonares estables o de menor tamaño. Lesión nodular periférica y engrosamiento pleural de aparición reciente en hemitorax izquierdo, que pueden corresponder a localizaciones pleurales secundarias. Opacidades reticulares probablemente secuelas actínicas, sin cambios.